Antecedentes clínicos: Disnea y elevación diafragmática izquierda.
Hallazgos: Tráquea y bronquios permeables. Ascenso del diafragma. Bandas atelectásicas basales bilaterales. No se observan focos de condensación ni nódulos sospechosos. Superficies pleurales normales, sin derrame. Aorta torácica y arteria pulmonar de calibre conservado. Corazón de tamaño normal. No se observan adenopatías hiliares o mediastínicas. Linfonodos cervicales inferiores y axilares normales. Estructura ósea sin lesiones activas o infiltrativas.
Impresión: Ascenso diafragmático. Banda atelectásicas basales.